Informe de TC de tórax

Hallazgos:
Árbol tráqueo-bronquial principal permeable. Tráquea con algunas secreciones. Mínimo enfisema centrolobulillar y paraseptal. No se identifican focos de consolidación ni nódulos pulmonares mayores de 5 mm. Atelectasias subsegmentarias bibasales. Grandes vasos mediastínicos de trayecto y calibre normal. Calcificaciones parietales aorticas, de arterias subclavia izquierda y coronarias. No se observa derrame pleural. No se observa linfonodos mediastínicos aumentados de tamaño. Corazón de tamaño normal. Vesicula bilar moderadamente distendida, con calculo calcificado de 9 mm. Aplastamiento del cuerpo vertebral de L1 -L2.

Impresión:
Mínimo enfisema pulmonar. Aterosclerosis aórtica y coronaria. Colelitiasis.